TOMOGRAFÍA COMPUTADA DE TÓRAX
HALLAZGOS: Árbol traqueo-bronquial principal permeable. Opacidades reticulares intersticiales bilaterales corticales, con predominio bibasal, que se acompañan opacidades en vidrio esmerilado y algunas bronquiectasias. Se aprecia un aparente respeto de las áreas subpleurales inmediatas hacia los segmentos comprometidos más superiores. Nódulos calcificados de hasta 3 mm, en los segmentos apicoposterior del LSI y superior del LII, benignos. Linfonodo paraaortico de 9 mm, inespecífico. Corazón aumentado de tamaño. Pericardio sin alteraciones. Tronco de la arteria pulmonar dilatada hasta 35 mm. Ateromatosis clacificada de aorta y sus ramas coronarias. No se observa derrame pleural. Esqueleto torácico sin lesiones destructivas.
IMPRESIÓN: Enfermedad intersticial pulmonar asociada a colagenopatía con patrón NSIP. Cardiomegalia y signos sospechosos de hipertensión pulmonar. Ateromatosis aortocoronaria.